Informe de TC de tórax
Hallazgos: El tejido de densidad de partes blandas con finas calcificaciones en mediastino medio y que determina estenosis de los bronquios lobares, no muestra cambios significativos en relación a estudio previo. Tráquea y bronquios principales permeables, con algunas secreciones traqueales. Bronquiectasias cilíndricas en língula y escasas en lóbulo medio, sin cambios. No se observan focos de condensación. Finas atelectasias subsegmentarias bilaterales. Numerosos nódulos pulmonares bilaterales menores de 5 mm, algunos calcificados, sin cambios. El nódulo de mayor tamaño, apical derecho y de 7 mm, tampoco muestra cambios. No han aparecido nuevos nódulos. Pericardio sin alteraciones. No se observa derrame pleural. Corazón de tamaño normal. Tenues calcificaciones coronarias. Tronco de la arteria pulmonar dilatado, mide 34 mm, sin cambios. Aorta torácica de calibre normal, elongada en su segmento descendente, presenta pequeñas calcificaciones en el arco y porción descendente. Linfonodos mediastínicos e hiliares menores a 10 mm, algunos calcificados. No se identifican lesiones óseas destructivas en esqueleto torácico. Nódulo tiroideo hipodenso derecho de 9mm.
Impresión: Signos de mediastinitis fibrosante, sin cambios significativos. Nódulos pulmonares bilaterales estables. Aumento de calibre del tronco de la arteria pulmonar, que puede traducir hipertensión pulmonar, sin cambios. Ateromatosis aortocoronaria.